Descripción de hallazgos: Se logra adecuada opacificidad de la arteria pulmonar y sus ramas, identificando defectos de llene en arteria pulmonar derecha, lobar superior, interlobar y segmentarias superiores, medias y basales a derecha. A izquierda se identifican trombos en rama lobar inferior, lingular y basales segmentarias. El tronco de la arteria pulmonar mide 24 mm. La relacion VD/VI es mayor a 1. Árbol tráqueo-bronquial principal permeable. Grandes vasos mediastínicos de trayecto y calibre normal. Fenómenos hipoventilatorios bibasales. No se ve infartos pulmonares. No se observa derrame pleural. No se observa linfonodos mediastínicos aumentados de tamaño.
Impresión: Tromboembolismo pulmonar agudo, signos de sobrecarga ventricular derecha.